Informe de TC de tórax
Hallazgos: La aorta torácica presenta un calibre normal en todos sus segmentos, sin alteraciones parietales significativas. En particular no se identifican flaps de disección, hematomas intramurales ni estenosis significativas. Tampoco identifico ductus persistente. Calcificación del ligamento arterioso. Las medidas aproximadas de la raíz y de la aorta torácica son: - Anillo aórtico 21 mm - Porción sinusal 22 mm - Unión sinotubular 18 mm - Aorta ascendente tubular 19 mm - Arco proximal 18 mm - Arco distal 17 mm - Istmo 16 mm - Aorta torácica 16 mm - Aorta a nivel del diafragma 15 mm. Normal origen de los vasos coronarios. Existe con dominancia. Troncos supraaórticos de configuración habitual, permeables y de calibre normal. Se observan cuatro venas pulmonares y como variante una vena independiente para el segmento posterior del lóbulo superior derecho, que drena normalmente la aurícula izquierda. Tronco de la arteria pulmonar aumentada de calibre, mide 31mm de diámetro. No identifico estenosis focales ni defectos de llene en tronco o sus ramas derecha e izquierda. Corazón de tamaño normal. La aurícula derecha mide 18 cm². Superficies pleurales y pericardio sin alteraciones. No se observa linfonodos mediastínicos mayores de 10 mm. Árbol traqueo-bronquial principal permeable. Pequeño divertículo del aspecto posterolateral derecho la tráquea. Pulmones sin imágenes de condensación ni nódulos sospechosos. Esqueleto torácico sin lesiones traumáticas ni destructivas evidentes.
Impresión diagnóstica: Examen sin hallazgos sugerentes de coartación aórtica ni ductus arterioso persistente. Aumento de diámetro del tronco de la arteria pulmonar.